TC de tórax

Hallazgos:
Árbol tráqueo-bronquial principal permeable. Tronco de la arteria pulmonar dilatado, mide 40 mm. Aorta de trayecto y calibre normal, con abundantes placas calcificadas en sus paredes. Linfonodos mediastínicos aumentados de tamaño. Los de mayor tamaño a nivel subcarinal, miden 21 mm en el eje menor. Enfermedad pulmonar difusa caracterizada por densidades irregulares, reticulo intralobulillar y panal. El compromiso es de predominio basal y periférico. Nodulo calcificado en el lóbulo superior derecho de aspecto benigno. No se observa derrame pleural. Corazón de tamaño normal. Calcificación del anillo de la válvula mitral.

Impresión diagnóstica:
Enfermedad pulmonar difusa con patron de fibrosis compatible con UIP. Dilatación de la arteria pulmonar, lo que puede traducir hipertensión pulmonar. Adenopatias mediastínica, lo que puede estar en asociación con su enfermedad pulmonar difusa.